Antecedentes:
Tos y disnea. Se dispone exámenes previos para comparar

Descripción de hallazgos:
Tráquea y bronquios permeables. Secreciones bronquiales. Leve dilatación cilíndrica bilateral. Persisten signos de enfermedad pulmonar intersticial caracterizado por opacidades lineales irregulares y leve vidrio esmerilado predominio periférico con algunos focos de fibrosis, de similar característica que en estudios anteriores. Engrosamiento septal bilateral, que estaba presente también en estudios anteriores, de contornos lisos. No se observa focos de condensación ni nódulos sospechosos. Superficies pleurales sin engrosamientos o derrame. Aorta torácica y arteria pulmonar de calibre conservado. Corazón de tamaño normal. No se observan adenopatías hiliares o mediastínicas. Estructura ósea sin lesiones destructivas o infiltrativas.

Impresión:
Signos inflamatorios bronquiales. Bronquiectasias bilaterales. Enfermedad pulmonar intersticial sin cambios significativos al comparar con estudio anterior.